Tomografía computada de tórax
Hallazgos: Examen técnicamente adecuado, con buena opacificación de la arteria pulmonar y sus ramas. Se observan grandes defectos de llene endovasculares compatibles con trombos a nivel de la bifurcación del tronco de la arteria pulmonar, arteria pulmonar derecha y arteria pulmonar izquierda, con extensión a casi la totalidad de las ramas segmentarias de ambas arterias pulmonares, respetando en forma parcial algunas ramas de los segmentos basales del LII. Tronco de la arteria pulmonar de 33 mm de diámetro. Relación VD/VI mayor a 1. Se observa reflujo de medio de contraste a la vena cava superior y venas hepáticas. Todos los hallazgos previamente mencionados resultan compatibles con sobrecarga ventricular derecha. Finas placas de ateroma calcificadas en el arco aórtico y aorta descendente. Arterias bronquiales dilatadas. Linfonodos mediastínicos de tamaño normal. Corazón de tamaño normal. Superficies pleurales y pericardio sin alteraciones. Árbol traqueo-bronquial principal permeable. Pulmones adecuadamente insuflados, sin imágenes de condensación.
Impresión: Tromboembolismo pulmonar masivo bilateral, con signos de sobrecarga ventricular derecha. Leve ateromatosis cálcica aórtica.